TC DE TÓRAX
HALLAZGOS: Árbol traqueo bronquial principal permeable, con engrosamiento bronquial difuso hasta las ramas segmentarias. Densidades lineales reticulares y bronquiectasias cilíndricas y varicosas, predominantemente en los lóbulos inferiores y en menor cuantía en los lóbulos superiores, sin mayores cambios con respecto a exámenes previos. No observo imágenes de condensación ni derrame pleural. La evaluación en expiración, muestra escasas áreas de atrapamiento aéreo en lóbulos superiores. Corazón aumentado de tamaño. Grandes vasos mediastínicos de trayecto normal. Tronco de la arteria pulmonar aumentada de calibre, mide 34 mm. Placas de ateroma calcificadas en arco y porción descendente de la aorta, en origen de la arteria subclavia derecha y en arterias coronarias. No se observan linfonodos mediastínicos mayores de 10 mm. Pericardio y superficies pleurales sin alteraciones. Esqueleto torácico sin lesiones destructivas o infiltrativas actuales. Catéter venoso yugular derecho con extremo distal en aurícula derecha. Esófago marcadamente dilatado, con contenido líquido en sus dos tercios caudales.
IMPRESIÓN: Tronco de la arteria pulmonar aumentado de calibre lo que puede traducir hipertensión pulmonar. Bronquiectasias bilaterales. Ateromatosis aórtica y coronaria. Dilatación esofágica a considerar en el contexto de su enfermedad de base.